Hallazgos: Examen técnicamente adecuado, con buena opacificación de la arteria pulmonar y sus ramas. No se observan defectos de llene en el árbol arterial pulmonar compatibles con trombos. Cámaras cardiacas con relación VD/VI < 1. Tronco de la arteria pulmonar de 29 mm de diámetro. Restantes grandes vasos mediastínicos de calibre normal, con ateromatosis difusa aorta coronaria y de ramas supra aórticas. No se observan linfonodos mediastínicos aumentados de tamaño. Superficies pleurales y pericardio sin alteraciones. Árbol traqueo-bronquial principal permeable. Pulmones adecuadamente insuflados, sin imágenes de condensación ni nódulos mayores de 4 mm. Cambios de esternotomía con alambres de esternorrafia continuos y clips metálicos mediastínicos.
Impresión diagnóstica: Examen sin evidencias de tromboembolismo pulmonar. Ateromatosa difusa aortocoronaria y de ramas supra aórticas.